TC de tórax
Hallazgos: Se compara con TAC previo del 30/11/2009. Nódulo de 2 mm en el segmento apical del lóbulo superior derecho. Dos nódulos de 3 mm de diámetro en el segmento apical del lóbulo inferior derecho. Nódulo de 3 mm en el segmento basal lateral del lóbulo inferior derecho. Nódulo de 2 mm en el segmento ápico-posterior del lóbulo superior izquierdo. Nódulo de 2 mm en el segmento basal ántero-medial del lóbulo inferior izquierdo. Granuloma calcificado de 4 mm de diámetro en el lóbulo inferior izquierdo. Arbol traqueobronquial principal permeable. Estructuras vasculares mediastínicas sin alteraciones. No se observa linfonodos mediastínicos aumentados de tamaño. Cámaras cardiacas de tamaño normal.
Impresión diagnóstica: Pequeños nódulos pulmonares de naturaleza indeterminada. No presentan variaciones con respecto a control previo.